TC de tórax
Hallazgos: Árbol traqueo-bronquial principal permeable. No se identifica focos de condensación ni nódulos sospechosos. Superficies pleurales y pericardio sin alteraciones. Corazón de tamaño normal. La arteria carótida común izquierda tiene su origen en el tronco braquiocefálico, como variante anatómica. Resto de grandes vasos mediastínicos de trayecto y calibre normales. No se observan linfonodos mediastínicos aumentados de tamaño. Dilatación del esófago torácico en toda su extensión, con abundante contenido alimentario asociado a hernia hiatal. Esqueleto torácico sin lesiones traumáticas ni infiltrativas evidentes.
Impresión diagnóstica: Dilatación de esófago torácico y hernia hiatal.